TC de tórax
Descripción de hallazgos: Examen técnicamente adecuado, con buena opacificación de la arteria pulmonar y sus ramas. No se observan defectos de llene en el árbol arterial pulmonar compatibles con trombos. Tronco de la arteria pulmonar mide 29 mm de diámetro. Cámaras cardiacas de tamaño conservado, con relación VD/VI < 1. Grandes vasos mediastínicos sin alteraciones. No se observan linfonodos mediastínicos aumentados de tamaño. Superficies pleurales y pericardio sin alteraciones. Árbol traqueo-bronquial principal permeable. Atelectasias subsegmentarias bibasales. Pequeño nódulo de aspecto triangular en el segmento anterior del lóbulo superior derecho (137), que impresiona corresponder a un linfonodo. Material de osteosíntesis en la cabeza humeral derecha
Impresión: Examen sin evidencias de tromboembolismo pulmonar. Atelectasia subsegmentaria bibasales.